TC de tórax

Descripción de hallazgos:
Vía aérea central principal permeable. No se identifican imágenes de condensación ni nódulos pulmonares sospechosos. Aorta torácica de calibre normal en todos sus segmentos. Presenta leve calcificación parietal en segmentos ascendente y descendente, y moderada calcificación en el arco. Troncos vasculares supraaórticos de configuración habitual, con algunas calcificaciones parietales en su origen. Tronco arterial pulmonar de calibre normal, mide 27 mm. Corazón aumentado de tamaño, con dilatación de cavidades izquierdas. Calcificaciones en el plano del anillo mitral y valvular aórtico. No se observa derrame pericárdico. El borde posterior del esternón contacta el pericardio y se encuentra aproximadamente a 5 mm de la pared del VD. No se identifican linfonodos mediastínicos mayores de 10 mm. Esqueleto torácico sin lesiones agresivas. Posible vertebra en mariposa T10. Nódulo suprarrenal izquierdo de 25 mm, con densidad menor de 10 UH, sugerente de adenoma.

Impresión diagnóstica:
Ateromatosis aórtica y de vasos supraaórticos, con leve calcificación parietal en aorta ascendente. Dilatación de cavidades izquierdas. Calcificaciones en el plano valvular mitral y aórtico. Adenoma suprarrenal izquierdo.